Tomografía computada de tórax

Descripción de hallazgos:
Válvula aórtica bicúspide, presentando rafes entre velos coronarios, y entre no coronario y el derecho, presenta apertura sistólica levemente disminuida, y una calcificación leve que compromete el aspecto posterior de la comisura. Los diámetros de la raíz aórtica (mm) son: Anillo 27. Senos 51. Unión seno tubular 42. Inmediatamente distal a la unión seno tubular se inicia un aneurisma gigante bilobulado, que alcanza diámetros de 11,6 x 9 cm, presenta una lobulación posterolateral derecha, de paredes levemente engrosadas y parcialmente calcificadas con aspecto de seudoaneurisma crónico. El aneurisma descrito comprime severamente a la arteria pulmonar derecha, la vena cava superior y vena pulmonar superior derecha, y determina marcada angulación y acodadura en la unión seno tubular lo que provocan una significativa compresión y estenosis del origen del tronco coronario izquierdo. Arco aórtico a izquierda, presentando origen conjunto entre la innominada y la carótida izquierda, diámetro a nivel de la zona 0 es de 35 mm, en la zona 2 mide 21 mm, y zona 3 20 mm , no hay signos de coartación aórtica. Los troncos supraaórticos se ven continuos, sin áreas de estenosis. Aorta descendente torácica de calibre normal, sin alteraciones parietales. La tráquea y grandes bronquios son permeables, parénquima pulmonar parcialmente insuflado, presentando fenómenos hipoventilatorios basales bilaterales. En la región sub aórtica del septo interventricular se aprecia cierre parcialmente calcificado efectivo de comunicación interventricular. Incidentalmente la imagen de abdomen superior se observa un nódulo exofítico en la mitad inferior del riñón derecho, que mide 27 mm, compatible con neoplasia de células renales.

Impresión:
Aneurisma gigante de la aorta ascendente, probablemente con componente de seudoaneurisma crónico, que determina compresión de arteria pulmonar derecha. Acodadura entre raíz aórtica y aneurisma de aorta ascendente, que determina compresión significativa del origen del tronco coronario izquierdo. Dilatación severa de la raíz aórtica. Válvula aórtica bicúspide tipo 2 de Sievers. Nódulo renal derecho de aspecto neoplásico.